Hallazgos: Opacidades reticulares periféricas de predominio basal, asociadas a bronquiectasias por tracción y a vidrio esmerilado. No se observa panal. Ha aparecido en vidrio esmerilado confluente principalmente en el segmento superior del lóbulo inferior izquierdo. Atelectasias subsegmentaria en segmento superior del lóbulo inferior derecho. No se identifican focos de condensación ni nódulos pulmonares sospechosos. Superficies pleurales y pericardio sin alteraciones. Aorta torácica de calibre y trayecto habituales. El tronco de la arteria pulmonar mide hasta 31 mm. Corazón de tamaño normal. No se identifica linfonodos mediastínicos aumentados de tamaño. Pequeña hernia hiatal por deslizamiento. No se observa lesiones óseas traumáticas ni destructivas.
Impresión: Enfermedad pulmonar intersticial fibrosante secundaria a colagenopatía, con patrón sugerente de NSIP, sin cambios significativos respecto a estudio previo. Opacidad en vidrio esmerilado en el LII que puede estar en contexto inflamatorio-infeccioso. Leve aumento de calibre del tronco de la arteria pulmonar. Pequeña hernia hiatal.